Hallazgos: Árbol traqueobronquial principal permeable. Algunas bronquiectasias cilíndricas en ambas bases. No se observa focos de condensación ni nódulos pulmonares de carácter sospechoso. Opacidades reticulares subpleurales que comprometen principalmente en el aspecto posterior de ambos lóbulos inferiores y, en menor medida, los aspectos laterales y anteriores de lóbulo medio y en la língula, asociado a algunas bronquiectasias por tracción y vidrio esmerilado, sin panalización. No se observa derrame pleural. Grandes vasos mediastínicos de calibre normal. Ateromatosis aórtica y de vasos supraaórticos. Corazón de tamaño normal. No observo derrame pericárdico. No identifico linfonodos mediastínicos aumentados de tamaño. No observo lesiones óseas de aspecto agresivo. Cambios degenerativos de columna dorsal.
Impresión: Enfermedad pulmonar difusa con algunos elementos de fibrosis, con patrón de probable UIP. Ateromatosis aórtica y vasos supraaórticos.